INFORME DE TC DE TÓRAX

HALLAZGOS:
Material de osteosíntesis de clavícula derecha. Tráquea y bronquios principales permeables, de calibre normal. Pequeño quiste enfisematoso en segmento anterior del lóbulo superior derecho. No se observa nódulos, condensación, derrame pleural ni neumotórax. No se observa linfonodos mediastínicos mayores a 10 mm. Grandes vasos mediastínicos de trayecto y calibre normal. Corazón de tamaño normal. Sin derrame pericárdico. Cambios degenerativos de la columna vertebral. Glándula tiroides aumentada de tamaño, con nódulos hipodensos bilaterales.

IMPRESIÓN:
Bocio nodular.